INFORME DE TC DE TÓRAX
HALLAZGOS: No se observan defectos de llene en el árbol arterial pulmonar compatibles con trombos. Tronco de la arteria pulmonar de 29 mm de diámetro. Cámaras cardiacas de tamaño conservado, con relación VD/VI < 1. Grandes vasos mediastínicos sin alteraciones. Neumomediastino periesofágico y en mediastino anterior asociado a enfisema subcutáneo cervical anterior y lateral y en la pared torácica derecha. Escaso neumoperitoneo. No se observan linfonodos mediastínicos aumentados de tamaño. Leve a moderado derrame pleural bilateral, mayor a derecha con calcificaciones pleurales basales posteriores izquierdas. Atelectasia del lóbulo inferior izquierdo, de la língula y de los segmentos basal posterior y lateral del lóbulo inferior derecho. Tráquea y bronquios principales permeables. Divertículo traqueal. Nódulo de 4mm en el segmento anterior del lóbulo inferior derecho de aspecto indeterminado. Marcapaso en zona pectoral izquierda con electrodos con sus extremos en la aurícula y ventrículo derechos. Sonda enteral con su extremo infradiafragmático. Lesión expansiva en los elementos posteriores derechos de C7 con reacción perióstica y destrucción de la cortical de aspecto agresivo. Se observa al menos 5 lesiones focales hipodensas hepáticas.
IMPRESIÓN: Examen sin evidencias de tromboembolismo pulmonar. Leve a moderado derrame pleural bilateral, mayor a derecha. Calcificaciones pleurales izquierdas. Atelectasia del lóbulo inferior izquierdo, de la língula y de los segmentos basal posterior y lateral del lóbulo inferior derecho. Neumomediastino periesofágico y en mediastino anterior asociado a enfisema subcutáneo cervical anterior y lateral y en la pared torácica derecha. Escaso neumoperitoneo. Lesión expansiva en los elementos posteriores derechos de C7 de aspecto agresivo y lesiones hipodensas hepáticas que se sugieren estudiar dirigidamente.